Hallazgos: Vía aérea principal permeable, con algunas secreciones en la tráquea y bronquio fuente izquierdo. También hay impactaciones mucosas en la vía aérea distal de los lóbulos inferiores. Ha aparecido extenso foco de condensación que compromete el segmento posterior del lóbulo superior derecho, con áreas con densidad líquida y una cavitación con contenido aéreo de 14 mm. También hay algunas opacidades en vidrio esmerilado peribroncovasculares de los lóbulos superiores y lóbulo medio. Atelectasia de los segmentos basales posteriores de los lóbulos inferiores. Han aparecido dos nódulos en el lóbulo superior izquierdo de 6 mm. No se observa derrame pleural ni neumotórax. Grandes vasos mediastínicos permeables y de calibre conservado. Calcificaciones parietales aórticas. Corazón de tamaño normal. Mínima cantidad de líquido pericárdico. Calcificaciones coronarias y en el plano valvular aórtico. No se observa adenopatías. Reservorio de quimioterapia en región pectoral derecha, con extremo distal de catéter en vena subclavia derecha. Catéter central derecho con extremo distal en vena cava superior. Nódulos tiroideos derechos hipodensos. Clips metálicos en el mediastino superior. Sonda enteral avanzada a estómago. No se observan lesiones óseas destructivas. Fractura con signos de consolidación en evolución del 10º arco costal derecho.
Impresión: Extenso foco condensación cavitado del lóbulo superior derecho y opacidades en vidrio esmerilado bilaterales, de aspecto inflamatorio - infeccioso. Dos nódulos del lóbulo superior izquierdo, posiblemente en el mismo contexto. Atelectasia de los lóbulos inferiores. Ateromatosis aortocoronaria. Nódulos tiroideos derechos.